TC DE TÓRAX
HALLAZGOS: Árbol traqueo-bronquial principal permeable. Pulmones adecuadamente insuflados, sin imágenes de condensación ni nódulos de aspecto sospechoso. Bandas atelectásicas en língula. Superficies pleurales sin alteraciones. Corazón de tamaño normal. Derrame pericárdico laminar, de similar cuantía respecto a estudio previo. Grandes vasos mediastínicos de trayecto y calibre normales. No se observan linfonodos mediastínicos aumentados de tamaño. Esqueleto torácico sin lesiones. Hemangioma de vertebra dorsal sin cambios respecto a estudio previo.
IMPRESIÓN: Examen sin evidencia de diseminación en tórax. Derrame pericárdico laminar.